HALLAZGOS: Vía aérea central principal permeable. No identifico imágenes de condensación ni nódulos pulmonares sospechosos. Parénquima pulmonar con patrón de atenuación uniforme. Banda atelectásica basal izquierda. Grandes vasos mediastínicos de calibre normal. El tronco de la arteria pulmonar mide 28 mm. Corazón de tamaño normal. Pericardio fino, sin derrame. Superficies pleurales sin alteraciones. No identifico adenopatías mediastínicas ni axilares. Esqueleto torácico sin lesiones infiltrativas ni destructivas evidentes. En los segmentos visibles del abdomen se observan cálculos calcificados en la vesícula biliar.
IMPRESIÓN: Estudio torácico no contrastado sin alteraciones significativas. Colecistolitiasis.